TOMOGRAFÍA COMPUTADA DE TÓRAX

HALLAZGOS:
Árbol tráqueo-bronquial principal permeable. Se ha desarrollado un extenso derrame pleural derecho con densidad homogénea, en rango líquido, con engrosamiento pleural y loculación que sugiere un derrame pleural complicado. Persiste condensación en el lóbulo inferior derecho con atelectasia completa y parcial en el lóbulo superior derecho y medio hacia posterior, sin signos de necrosis y con broncograma. En el lado izquierdo se observa leve derrame y condensación con atelectasia adyacente. Linfonodos mediastínicos levemente aumentado de tamaño. Corazón de tamaño normal. Calcificaciones en arterias coronarias. Grandes vasos mediastínicos de calibre normal. Aorta alongada. Vasos supraaórticos con trayectos tortuosos. Calcificaciones aórticas y en troncos arteriales supraaórticos. Vía venosa central subclavia derecha con extremo en aurícula derecha. Nódulos en el lóbulo tiroideo izquierdo de hasta 6 mm. Sonda esofágica con extremo en abdomen. Cambios degenerativos en la columna dorsal.

IMPRESIÓN DIAGNÓSTICA:
Extenso derrame pleural derecho loculado, que puede corresponder a un empiema. Condensación y atelectasia de gran parte del pulmón derecho, mayor en el lóbulo inferior. Leve derrame izquierdo y condensación adyacente. Nódulos tiroideos.